Tomografía computada de tórax

Hallazgos:
La aorta torácica presenta calibre normal en todos sus segmentos, sin identificar flaps de disección, imágenes de sugerentes de hematomas intramurales ni estenosis significativas. Origen convencional de los troncos vasculares supraaórticos, observándose permeables y de calibre conservado. Leve dilatación de la arteria subclavia derecha posterior a la emergencia de la arteria vertebral, esta última también se observa dilatada y tortuosa en su segmento visible. Vasos carótideos comunes de calibre y origen habitual. Los principales ramas viscerales abdominales se identifican de calibre conservado y permeables. Como variante anatómica se observa doble arteria renal bilateral. El tronco de la arteria pulmonar mide 16 mm. Venas cava superior e inferior de trayecto habitual. No identifico drenajes venosos anómalos. Corazón de tamaño normal. Pericardio fino, sin derrame. Árbol traqueo bronquial principal permeable. Bronquiectasias varicosas del segmento lingular inferior, del lóbulo medio y del segmento basal posterior izquierdo. No se identifica derrame pleural. Identifico adenopatías mediastínicas. Placas de fijación anterior y tornillos en la columna cervical baja. Acuñamiento anterior y fractura del cuerpo vertebral D8. Como variante anatómica se identifica el hígado de morfología en silla de montar.

Impresión diagnóstica:
Bronquiectasias varicosas bilaterales. Cambios postquirúrgicos en columna cervical y fractura por aplastamiento del cuerpo vertebral D8.